Descripción de hallazgos: Árbol traqueo -bronquial principales permeables. Engrosamiento bronquial difuso. No se identifican imágenes de condensación ni nódulos sospechosos Aorta torácica de aspecto tortuoso, con dilatación de la porción ascendente que alcanza un calibre máximo de 40 mm. Aorta descendente de 19 mm. Se observan escasas placas calcificadas parietales. Tronco de la arteria pulmonar de calibre normal. Resto de los grandes vasos mediastínicos de calibre y trayecto conservado. Superficies pleurales y pericardio sin alteraciones. Corazón de tamaño normal. Calcificaciones en CD, DA y en menor cuantía en circunfleja. No se identifican linfonodos mediastínicos aumentado de tamaño. Esqueleto torácico sin lesiones de aspecto infiltrativo ni destructiva evidente. Suturas metálicas esternotomía en línea media, continuos. No hay contacto directo entre la cara posterior del esternón y estructuras cardíacas o grandes vasos del mediastino. Distancia mínima esternón - ventrículo derecho de 10 mm aproximadamente a nivel de la sutura esternal más caudal. Válvula protésica aórtica mecánica de 20 mm, con ángulos de apertura de 63° y 60°, y ángulos de cierre de 28° y 29° respectivamente.
Impresión: Prótesis mecánica valvular aórtica con limitación de los ángulos de apertura. Leve dilatación de la aorta ascendente, ateromatosis aortocoronaria.